TOMOGRAFÍA COMPUTADA DE TÓRAX
DESCRIPCIÓN DE HALLAZGOS: Árbol traqueo-bronquial principal permeable. Leve engrosamiento bronquial bilateral. No observo focos de condensación. Opacidades reticulares intralobulillares subpleurales y de ubicación peribroncovascular, de predominio en el tercio medio de ambos campos pulmonares, mayor a derecha, asociado a algunas bronquiectasias por tracción en las regiones medias y basales bilaterales, mayores en segmentos superior del LID y basal posterior del LII, de significativa mayor magnitud que el examen anterior. Disminución de volumen y atelectasias subsegmentarias basales izquierdas. No se logra identificar nódulo del segmento basal posterior del LID. Nódulos menores a 3 mm, calcificados, sin cambios. Existen cambios postquirúrgicos de la porción más periférica del lóbulo inferior derecho. No se observa derrame pleural ni pericárdico. Corazón de tamaño normal. Vasos mediastínicos de trayecto y calibre normales. Ateromatosis calcificada aorto-coronaria y de los troncos supraaórticos. No observo linfonodos mediastínicos e hiliares aumentados de tamaño. Porciones visibles de glándula tiroides de aspecto normal. Esqueleto torácico sin lesiones óseas destructivas. Fenómenos degenerativos de la columna dorsal.
IMPRESIÓN: Opacidades reticulares bilaterales de predominio en el tercio medio del campo pulmonar derecho y basal izquierdo, asociado a bronquiectasias por tracción de mayor magnitud que en examen anterior, hallazgos que pueden estar en el contexto de exacerbación pulmonar de su enfermedad de base, otra posibilidad es una causa inflamatoria- infecciosa subyacente. Ateromatosis calcificada aorto-coronaria y de los troncos supraaórticos.